Descripción de hallazgos:
Árbol traqueo-bronquial principal permeable. Pulmones sin imágenes de condensación ni nódulos sospechosos. Algunas tenues opacidades en vidrio esmerilado periféricas en los lóbulos inferiores, mayor a derecha. Superficies pleurales y pericardio sin alteraciones. Corazón de tamaño normal. Grandes vasos mediastínicos de trayecto y calibre normales. No se observa linfonodos mediastínicos mayores de 10 mm. Esqueleto torácico sin lesiones traumáticas ni infiltrativas evidentes. Extremo distal de catéter reservorio en vena cava superior.

Impresión:
Sin evidencia de diseminación secundaria. Tenue vidrio esmerilado bibasal, inespecífico, puede ser de origen inflamatorio o traducir enfermedad intersticial inicial.